Descripción de hallazgos: Vía aérea principal permeable. No se observa imágenes de condensación. Nódulo sólido de 2 mm en el segmento lateral del lóbulo medio (imagen 142). Dos nódulos sólidos de 4 mm en segmentos basal lateral y basal posterior del lóbulo inferior izquierdo. No se observa derrame pleural ni neumotórax. Grandes vasos mediastínicos de calibre y trayecto normales. Corazón de tamaño normal. Linfonodos mediastínicos e hiliares de tamaño normal.
Impresión: Pequeños nódulos pulmonares bilaterales de naturaleza indeterminada.